TC de tórax

Hallazgos:
Examen técnicamente adecuado, con buena opacificación de la arteria pulmonar y sus ramas. No se observan defectos de llene en el árbol arterial pulmonar compatibles con trombos. Tronco de la arteria pulmonar de 28 mm de diámetro. Cámaras cardiacas de tamaño conservado, con relación VD/VI < 1. Aorta de calibre conservado, con placas de ateroma mixtas parietales y en troncos supraaórticos. No se observan linfonodos mediastínicos mayores de 10 mm. Superficies pleurales y pericardio sin alteraciones. Leve derrame pleural derecho y laminar a izquierda. Árbol traqueo-bronquial principal permeable. Extensos focos de condensación que comprometen los segmentos apical y posterior del LSD, porción central y segmento medial del lóbulo medio y parcialmente el segmento superior del lóbulo inferior ipsilateral. Mínimo enfisema centrolobulillar e imágenes quísticas en la periferia del lóbulo medio. Esqueleto torácico sin lesiones traumáticas ni infiltrativas evidentes.

Impresión:
Examen sin evidencias de tromboembolismo pulmonar. Extensos focos de condensación pulmonares derechos, compatibles con neumonía multilobar. Leve derrame pleural derecho y laminar izquierdo. Enfisema pulmonar. Ateromatosis aórtica y de troncos supraaórticos.